TOMOGRAFÍA COMPUTADA DE TÓRAX

HALLAZGOS:
Adecuado contraste de arterias pulmonares principales. Defectos de llene centrales en ramas segmentarias anterior del lóbulo superior derecho, basal lateral del lóbulo inferior derecho, basal anteromedial del lóbulo inferior izquierdo y subsegmentarias de lóbulos superiores e inferiores compatibles con trombos. No hay representación de la rama arterial pulmonar de la língula. La arteria pulmonar es de calibre normal, mide 2,6 cm. Corazón de tamaño conservado, sin desviación de septo y con relación VD/VI menor a 1. Engrosamiento de las paredes del ventrículo izquierdo. Finas calcificaciones en el plano valvular mitral. Aorta de calibre normal, con placas de ateroma calcificadas parietales. No se observa linfonodos mediastínicos mayores de 10 mm. Árbol tráqueo-bronquial permeable. No se observan focos de condensación ni nódulos mayores a 3 mm. Bandas parenquimatosas densas, algunas asociadas a leve retracción del parénquima pulmonar adyacente y atelectasias subsegmentarias bilaterales. Fenómenos atelectásicos en los lóbulos inferiores. Engrosamiento pleural derecho difuso, con compromiso cisural. No se observa derrame pleural. Alteración de la densidad del esqueleto torácico, con múltiples imágenes osteoliticas en columna dorsal, costillas, esternón, escápulas y húmeros, asociadas a aplastamientos vertebrales múltiples. Leve dilatación de la vía biliar intra y extrahepática. Clips metálicos en región mamaria derecha.

IMPRESIÓN:
Signos de tromboembolismo pulmonar segmentario y subsegmentario bilateral de aspecto reciente, sin signos de sobrecarga ventricular derecha. Engrosamiento pleural derecho. Atelectasias bilaterales. Lesiones óseas compatibles con implantes secundarios. Hipertrofia ventricular izquierda. Ateromatosis cálcica aórtica.